Tomografía computada de tórax

Hallazgos:
Examen limitado por artefacto de movimiento respiratorio y adquisición en espiración. Vía aérea central permeable. Leve enfisema pulmonar paraseptal. Disminución de volumen de los lóbulos inferiores. Opacidades reticulares periféricas pulmonares bilaterales, de predominio basal, asociadas a bronquiolectasias por tracción y a calcificaciones puntiformes, de leve mayor cuantía que en examen previo, no ha aparecido panalización. Condensación peribroncovascular nodular en el segmento lingular, asociada a leve retracción del parénquima adyacente, que no estaba presente en examen previo. Sin lesiones óseas de carácter agresivo. Dilatación de aorta ascendente, mide 40 mm. Algunas calcificaciones parietales aórticas. Tronco arterial pulmonar de calibre normal. Corazón de tamaño normal. Calcificaciones en arterias coronarias y en el plano valvular aórtico, no se observa derrame pericárdico. No se identifica derrame pleural y adenopatías. Divertículos en colon descendente, sin signos de complicación. Vesícula biliar no distendida, con dos calcificaciones de 3 mm en el lumen.

Impresión diagnóstica:
Enfisema pulmonar y enfermedad pulmonar intersticial fibrosante con patrón de probable neumonía intersticial usual, con leve progresión. Condensación peribroncovascular en la língula, no presente en examen previo, pudiera ser de origen neoplásico. Ateromatosis aortocoronaria. Dilatación de aorta ascendente. Colelitiasis.